Tomografía computada de tórax
Descripción de hallazgos: Árbol tráqueo-bronquial principal permeable. Grandes vasos mediastínicos de trayecto y calibre normal. Parénquima pulmonar sin imágenes de condensación ni nódulos. Atelectasias subsegmentarias bibasales. No se observa derrame pleural. Linfonodo de 7 mm en mediastino anterior. Corazón de tamaño normal.
Impresión: Linfonodo prominente preaortico, si bien no cumple criterio de tamaño para considerar como adenopatía.